Tomografía computada de tórax
Descripción de hallazgos: Arbol tráqueo bronquial principal permeable. No se observan focos de condensación pulmonar. Nódulo no calcificado de 4 mm. en el segmento anterior del lóbulo superior derecho, sin cambios. Otra opacidad nodular pequeña es visible en el lóbulo inferior derecho también sin variaciones. No se observan nuevos nódulos pulmonares. Engrosamiento focalizado pleural basal derecho sin cambios. Linfonodo pre-vascular de 8 mm. sin cambios. No se observan adenopatías mediastínicas. Aorta y vena cava superior de calibre normal. Esófago torácico sin alteraciones. Corazón de tamaño normal.
Impresión: Pequeño nódulo pulmonar no calcificado del lóbulo superior derecho, sin cambios respecto a examen previo.